Hallazgos: Árbol traqueo-bronquial principal permeable. Escasas secreciones traqueales. No se observa imágenes de condensación. Destaca la aparición de un nódulo pulmonar de 10 mm en el segmento basal posterior del lóbulo inferior derecho (imagen 146) que no era visible en estudio previo. Han aparecido también otros pequeños nódulos pulmonares sólidos en el segmento lateral del lóbulo medio (imagen 209) y otro en el segmento basal posterior del lóbulo inferior derecho (imagen 239), ambos de 4 mm. Aumento significativo del tamaño de los nódulos pulmonares de los segmentos basal posterior derecho que actualmente mide 8 mm y antes era de 5 mm (imagen 212), en segmento basal posterior del lóbulo inferior izquierdo que antes era de 2 mm y actualmente mide 5 mm (imagen 264) y otro en el segmento basal posterior del lóbulo inferior izquierdo a nivel de la bifurcación de los bronquios que antes medía 3 mm y que actualmente mide 9 mm (imagen 237). Discreto aumento de tamaño del nódulo del segmento medial del lóbulo medio, que mide 3mm y antes era de 2 mm. (imagen 225). El nódulo de 2 mm en segmento apical del lóbulo superior izquierdo (imagen 61) actualmente de menor densidad y que corresponde a un foco de impactación mucosa. También se identifican otras imágenes de impactación mucosa en segmento apical del lóbulo derecho (p.ej. imagen 102). Algunos granulomas calcificados bilaterales menores de 3 mm. Persisten sin cambios significativos el retículo periférico intralobulillar y las tenues opacidades en vidrio esmerilado bilaterales de predomino basal, con aisladas bronquiolectasias por tracción. No se observa panalización. Atelectasias subsegmentarias basales posteriores. Mínimo enfisema pulmonar paraseptal. Superficies pleurales y pericardio sin alteraciones. Corazón de tamaño normal. Finas calcificaciones en vasos coronarios. Grandes vasos mediastínicos de trayecto normal. Aorta ascendente de hasta 40 mm. Calcificaciones parietales del arco aórtico, del origen de la arteria subclavia izquierda y en tronco arterioso. No se observa linfonodos mediastínicos aumentados de tamaño. Esqueleto torácico sin lesiones traumáticas ni infiltrativas evidentes.
Impresión diagnóstica: Han aparecido nuevos nódulos pulmonares con uno de mayor tamaño de 10 mm, de aspecto sospechoso. También algunos nódulos pulmonares han aumentado significativamente de tamaño, el mayor de ellos de 9 mm. Hallazgos a considerar en contexto de antecedente de neoplasia de base. Signos de enfermedad pulmonar difusa con escasos elementos de fibrosis, estable. Mínima dilatación de aorta ascendente, sin cambios. Ateromatosis aortocoronaria y de vasos supraaórticos. Mínimo enfisema pulmonar.